Tomografía computada de tórax
Hallazgos: Tráquea y bronquios principales permeables. Algunos bronquios centrales y otros periféricos tienen sus paredes irregulares y algo engrosadas. Extensas áreas de aumento de densidad en vidrio esmerilado de distribución parcheada, sin predilección zonal, asociadas a algunos micromódulos de distribución cisural y subpleural. Se observan además múltiples nódulos pulmonares de distintos tamaños, distribuidos al azar y de contornos bien definidos, el mayor de ellos de 2.2 cm. ubicado en el segmento anteromedial del Lóbulo inferior izquierdo, de morfología irregular, poliédrica. Linfonodos mediastínicos aumentados en número en ventana aorto pulmonar y espacio pre-traqueal anterior. Vasos mediastínicos de calibre normal. Corazón levemente aumentado de tamaño.
Impresión: Las alteraciones visibles en el parénquima pueden corresponder a un Linfoma Pulmonar (Maltoma). Indispensable correlación histológica.